Hallazgos: Se logra adecuado contraste a nivel de arteria pulmonar y ramas segmentarias. No se observan defectos de llene sugerentes de trombos. Arteria pulmonar a nivel de la bifurcación de calibre normal. Adecuada relación Aorta / A. Pulmonar. Cámaras cardiacas de tamaño normal. Relación VD/VI menor a 1. Árbol tráqueo-bronquial principal permeable. Grandes vasos mediastínicos de trayecto y calibre normal. Ateromatosis aórtica. Condensación en segmentos basales posteriores del lóbulo inferior derecho. Derrame pleural derecho de leve cuantía. No se observa linfonodos mediastínicos aumentados de tamaño. Nódulo del lóbulo tiroideo izquierdo con calcificaciones. Sonda esofágica que alcanza el lúmen gástrico.
Impresión: Examen sin evidencia para tromboembolismo pulmonar. Condensación del lóbulo inferior derecho. Derrame pleural derecho de leve cuantía. Nódulo tiroideo izquierdo, se sugiere evaluar con ecografía.